TC DE TÓRAX

HALLAZGOS:
Vía aérea principal permeable. Algunas bronquiectasias cilíndricas y quísticas bilaterales. Focos de relleno alveolar y en vidrio esmerilado nodulares periféricos en las regiones apicales y posteriores de los lóbulos superiores y peribroncovasculares en la língula, este último de morfología perilobulillar. Otros focos de relleno alveolar más pequeños periféricos en el segmento basal lateral del lóbulo inferior derecho. Nódulo pulmonar sólido subpleural de 6 mm en el segmento anterior del lóbulo superior derecho (imagen 99) y de 6 mm en el segmento apicoposterior de lóbulo superior izquierdo (imagen 63). Opacidad focal pulmonar retráctil de 18 mm apicoposterior del lóbulo superior izquierdo, sin cambios desde 2016. Cisura accesoria del lóbulo inferior derecho, como variante anatómica. Leve enfisema pulmonar paraseptal. Quiste pulmonar adyacente a la cisura menor de 20 mm en el lóbulo inferior derecho, inespecífico. No se observa derrame pleural. Grandes vasos mediastínicos de calibre normal. Calcificaciones parietales aórticas. Corazón de tamaño normal. Calcificaciones en arterias coronarias. No se observa derrame pericárdico. No se observa adenopatías mediastínicas. Esqueleto torácico sin lesiones traumáticas por destructivas. Nódulo renal cortical izquierdo hiperdenso de 16 mm.

IMPRESIÓN:
Focos de relleno alveolar periféricos bilaterales, de predominio en lóbulos superiores, que pueden ser de origen inflamatorio - infeccioso. Como diagnóstico diferencial considerar neumonía organizada. Bronquiectasias bilaterales. Ateromatosis aortocoronaria. Pequeños nódulos pulmonares bilaterales de naturaleza indeterminada.